Tomografía computada de tórax
Descripción de hallazgos: Adecuado contraste de arteria pulmonar y sus ramas principales. No se observa defecto de llene sugerente de trombos. Tronco de la arteria pulmonar de calibre normal, en este examen mide 27 mm. Corazón de tamaño conservado, con una relación VD/VI menor a 1. No se observa derrame pericárdico. Aorta torácica permeable, de trayecto y calibre normales. Árbol traqueo bronquial principal permeable. Cambios posquirúrgicos en lóbulo medio e inferior derecho, con engrosamiento del intersticio periférico y atelectasia adyacente. Persisten los focos de condensación del lóbulo superior derecho con leve mayor tamaño, y con contornos mejor definidos. Atelectasia subsegmentarias bibasales. No se observa nódulos pulmonares mayores de 4 mm. Hidroneumotórax derecho loculado, de menor cuantía que en estudio previo. Linfonodos mediastínicos de tamaño normal. Menor extensión del enfisema de las partes blandas de la pared torácica derecha.
Impresión: Examen sin evidencia de tromboembolismo pulmonar. Focos de condensación del lóbulo superior derecho de leve mayor extensión que en estudio previo. Hidroneumotorax derecho loculado de menor cuantía. Cambios postquirúrgicos en el pulmón derecho.